Descripción de hallazgos:
Examen técnicamente adecuado, con buena opacificación de la arteria pulmonar y sus ramas. No se observa defectos de llene en el árbol arterial pulmonar compatibles con trombos. Tronco de la arteria pulmonar de 33 mm de diámetro. Cámaras cardiacas de tamaño conservado, con relación VD/VI < 1. Calcificaciones coronarias. Minima cantidad de líquido pericárdico. Grandes vasos mediastínicos de configuración habitual. Aorta elongada. Calcificaciones parietales aorticas y de vasos supra-aórticos. Origen común del tronco braquicefálico derecho y arteria carótida común izquierda, como variante constitucional. Tráquea y vía aérea principal permeable. Engrosamiento bronquial asociado a bronquiectasias cilíndricas y bronquiolectasias por tracción bilaterales, más evidentes a derecha, sin variacion respecto a estudio previo. Pulmones de volumen conservado. Vidrio esmerilado parchado bilateral, asociado a retículo intralobulillar periférico, con relativo respeto de los recesos costofrénicos y mayor compromiso de en la región media y superiores. Algunas imágenes quísticas en el segmento basal medial del LII, sin panal, sin cambios significativos. Atelectasias subsegmentarias en segmentos basales posteriores. No se observan imágenes de condensación ni nódulos sospechosos mayores de 4 mm. Leve derrame pleural derecho y laminar izquierdo. Linfonodos mediastínicos de tamaño conservado, algunos calcificados subcarinales derechos. Esqueleto torácico sin lesiones infiltrativas. Hernia hiatal. Nódulo tiroideo izquierdo de 6 mm, sin cambios.

Impresión diagnóstica:
Examen sin evidencias de tromboembolismo pulmonar. Signos de enfermedad pulmonar fibrosante, patrón no UIP, sin cambios significativos respecto a estudio previo. Signos de hipertension pulmonar. Leve derrame pleural derecho, laminar izquierdo. Minimo derrame pericardico. Atermatosis aórto- coronaria. Hernia hiatal.